Hallazgos:
No se observan imágenes de condensación. Nódulo sólido de 7 mm del segmento basal lateral del LID. Superficies pleural y pericárdica sin alteraciones. Corazón de tamaño aumentado. Grandes vasos mediastínicos de calibre y trayecto conservado. Calcificaciones de los velos de la válvula aórtica, principalmente el posterior, asociado a placas ateromatosas calcificadas en la unión sinotubular y otra aislada en aorta ascendente pared anteromedial. El tronco de la arteria pulmonar mide 28 mm. No se observan linfonodos mediastínicos mayores a 10 mm. Esqueleto torácico sin lesiones destructivas y suturas metálicas de esternorrafia en línea media, bien situados, sin fracturas. La ultima asa de alambre se encuentra en estrecho contacto con la pared libre del VD.

Impresión diagnóstica:
Leve cardiomegalia. Calcificación de la válvula aórtica y ateromas calcificados de aorta ascendente. Nódulo pulmonar del LID, de aspecto indeterminado.